Tomografía computada de tórax

Descripción de hallazgos:
Se logra adecuado contraste a nivel de arteria pulmonar y ramas segmentarias. No se observan defectos de llene sugerentes de trombos. Arteria pulmonar a nivel de la bifurcación de calibre normal, mide 25 mm. Cámaras cardiacas de tamaño normal, sin desviación de septo y con relación VD/VI menor a 1. Árbol tráqueo-bronquial principal permeable. Grandes vasos mediastínicos de trayecto y calibre normal. Pulmones sin imágenes de condensación ni nódulos. Opacidades en banda de aspecto atelectásico bibasales. No se observa derrame pleural. No se observa linfonodos mediastínicos aumentados de tamaño. Marcada dilatación de la vía biliar intrahepática, que impresiona secundaria a la presencia de una lesión a nivel de la confluencia de los hepáticos

Impresión:
Examen sin evidencias de tromboembolismo pulmonar. Marcada dilatación de la vía biliar intrahepática, que impresiona secundaria a la presencia de una lesión a nivel de la confluencia de los hepáticos